Hallazgos:
Examen limitado por artefacto de movimiento respiratorio. Vía aérea principal permeable. Leve engrosamiento bilateral de las paredes bronquiales. No se observa focos de condensación. Bandas atelectásicas en lóbulo inferior derecho. Tenues opacidades en vidrio esmerilado pulmonares bilaterales de predominio central. Imagen quistica de 12 mm en la língula, sin cambios. No se observa derrame pleural. Grandes vasos mediastínicos de calibre conservado. Defectos de llene centrales en rama derecha de la arteria pulmonar, con extensión a ramas lobares y segmentarias, en rama para los segmentos basales lateral y anteromedial del lóbulo inferior izquierdo compatibles con trombos. Corazón de tamaño normal. No se observa derrame pericárdico. Catéter central izquierdo con extremo en aurícula derecha. Linfonodos mediastínicos de tamaño normal, varios de ellos calcificados. Sonda enteral avanzada a abdomen. Hernia hiatal por deslizamiento, con fondo gástrico ascendido al tórax. Pequeñas imágenes nodulares hipodensas tiroídeas bilaterales. Alambres de cerclaje esternal continuos. Disminución de altura del cuerpo vertebral T12.

Impresión:
Hallazgos compatibles con tromboembolismo pulmonar bilateral, sin signos de sobrecarga ventricular. Hernia hiatal por deslizamiento. Nódulos tiroídeos.